Tomografía computada de tórax
Descripción de hallazgos: Vía aérea central permeable. Pulmones levemente hiperinsuflados, presentando moderado enfisema homogéneo. No se demostró nódulos pulmonares sospechosos. Superficies pleurales, pericardio sin alteraciones. Corazón y vasos del mediastino de calibre y trayecto normal, ateroma parcialmente calcificado del arco y segmento descendente aorta torácica, con placas de superficie irregular. No hay adenopatías mediastínicas.
Impresión diagnóstica: Sin evidencia de diseminación torácica.